TC de tórax
Hallazgos: Tráquea y bronquios principales permeables. Múltiples micronódulos bilaterales de predominio en lóbulos superiores, la mayoría de ellos en localización subpleural y otros agrupados peribroncovasculares principalmente en el lóbulo superior izquierdo. Además en el segmento anterior del LSD se identifica dos nódulos sólidos de 6 mm (Imagen 151) y otro de 5 mm (Imagen 135). Nódulos sólidos adyacentes a la cisura menor, posiblemente linfonodos. No se observa focos de condensación. Bandas atelectásicas subsegmentarias basales bilaterales y en la língula. No se observa derrame pleural ni pericárdico. Corazón de tamaño normal. Grandes vasos mediastínicos de calibre y trayecto habituales. Linfonodos mediastínicos aumentados de densidad, especialmente paratraqueales inferiores, ninguno mayor de 10 mm. No se observa lesiones óseas infiltrativas. Pequeño nódulo cortical renal derecho con densidad de tejido adiposo, de 6 mm, con caracteres de angiomiolipoma.
Impresión: Patrón micronodular de distribución perilinfática, que, dados los antecedentes, es compatible con neumoconiosis (silicosis). Nódulos pulmonares en el LSD, inespecíficos.